Tomografía computada de tórax
Hallazgos: Árbol traqueo-bronquial principal permeable. Pulmones adecuadamente insuflados, sin imágenes de condensación. Nódulos aplanados de 4 mm en la língula (im 103) y LII (im 100), que no ha variado respecto estudio previo.. Superficies pleurales y pericardio sin alteraciones. No se observa derrame pleural. Corazón de tamaño normal. Aorta y arteria pulmonar de calibre normal. No se observa adenopatías mediastínicas. Esqueleto torácico sin lesiones traumáticas ni infiltrativas evidentes. Reservorio subcutáneo pectoral derecho con catéter con extremo en VCS.
Impresión: Pequeños nódulos pulmonares izquierdos inespecíficos, estables en tamaño.